Tomografía computada de tórax
Antecedentes clínicos: Evaluación de accesos venosos para hemodiálisis.
Hallazgos: Catéter de diálisis ingresa por la vena yugular interna derecha con extremo en la aurícula derecha. La vena subclavia derecha de calibre normal, sin evidencia de trombo o estenosis. La vena yugular interna disminuida de calibre a la altura del ingreso del catéter. El tronco venoso braquiocefálico derecho distal y vena cava superior proximal presentan signos de trombosis previa y el lumen levemente mayor que el diámetro del catéter. El calibre se recupera a la altura del cayado de la vena ácigos y disminuye a la altura del ingreso a la aurícula derecha. La vena yugular interna izquierda presenta leve disminución del calibre distal no significativo. La vena subclavia izquierda se observa de leve menor calibre con diámetro de al menos 5,5 mm. El tronco venoso braquiocefálico izquierdo se observa disminuido de calibre en el tercio medio secundario a una trombosis previa con un diámetro disminuido hasta 3 mm. Vena cava inferior permeable y de calibre normal. Aterosclerosis aórtica. Hipertrofia ventricular izquierda difusa. No se observan focos de condensación o derrame pleural.